Informe de TC de tórax

Hallazgos:
Árbol traqueo-bronquial principal permeable. con algunas secreciones a nivel de la tráquea. Atelectasia subsegmentarias lingulares y de los segmentos basales de los lóbulos inferiores Atelectasia pasiva parcial del lóbulo inferior derecho Foco de condensación, de bordes parcialmente definidos con opacidades en vidrio esmerilado periféricas, en el segmento posterior del lóbulo superior derecho y otros focos de menor tamaño en el lóbulo medio. No se observa nódulos de aspecto sospechosos. Derrame pleural moderado a derecha y marginal a izquierda de densidad líquida, sin tabicaciones. Silueta cardíaca levemente aumentada de tamaño. Pericardio fino. Grandes vasos mediastínicos de trayecto conservados. Tronco de la arteria pulmonar mide 34 mm en su eje transverso, la aorta ascendente mide 34 mm en el mismo eje. Ateromatosis cálcica aorto-coronaria y de los vasos supraaórticos. Tortuosidad de la aorta descendente No se observa linfonodos mediastínicos aumentados de tamaño. Acuñamiento anterior del cuerpo vertebral L1 Nódulo de mama izquierda alargado, de 14 mm. Hígado disminuido de tamaño de bordes romos y contornos nodulares Cálculo en el bacinete de la vesícula biliar.

Impresión diagnóstica:
Focos de condensación, asociado a tenues opacidades en vidrio esmerilado, en el lóbulo superior derecho y lóbulo medio que podría estar en contexto de cuadro inflamatorio - Infeccioso. Derrame pleural bilateral moderado a derecha y leve a izquierda. Atelectasia pasiva en el lóbulo inferior derecho. Signos sugerentes de hipertensión pulmonar. Ateromatosis aorta-coronarias. Fractura por aplastamiento del cuerpo vertebral de L1. Nódulo de mama izquierda.